Informe de TC de tórax
Descripción de hallazgos: En relación a examen previo persiste derrame pleural bilateral que ha aumentado a derecha, asociado a atelectasia global del lóbulo inferior derecho y parcial del inferior izquierdo y superior derecho. Aorta y arteria pulmonar de calibre normal. Ateromatosis cálcica aórtica. No se observa neumotórax. Cardiomegalia, clips de revascularización coronaria en mediastino. Tráquea y bronquios principales permeables, con acúmulos de secreciones en bronquio fuente derecho. Linfonodos aortopulmonares e hiliares izquierdos y nódulo en lóbulo superior izquierdo calcificado, sin cambios respecto a examen previo.
Impresión: Derrame pleural bilateral mayor a derecha, que impresiona de mayor cuantía al comparar con exámenes previos, con atelectasia secundaria de los lobulos inferiores y del lobulo superior derecho. Ateromatosis cálcica aórtica. Cardiomegalia.